Informe de TC de tórax
Hallazgos: Examen técnicamente adecuado, con buena opacificación de la arteria pulmonar y sus ramas. No se observa defectos de llene en el árbol arterial pulmonar compatibles con trombos. Tronco de la arteria pulmonar de 24 mm de diámetro. Cámaras cardiacas de tamaño conservado, con relación VD/VI < 1. Pericardio sin alteraciones. Grandes vasos mediastínicos sin alteraciones. Placas ateromatosas en el cayado aórtico, aorta descendente y coronarias. Linfonodos mediastínicos de tamaño conservado. No se observa derrame pleural. Tráquea y bronquios principales permeables. Bronquiectasias cilíndricas en el lóbulo inferior izquierdo y língula, con tapones mucosos y atelectasia parcial de dichos segmentos. Atelectasia parcial del segmento basal posterior del lóbulo inferior derecho. No se observa nódulos sospechosos. Trazas de enfisema centroacinar. Esqueleto torácico con severa incurvación escoliótica de columna dorsolumbar de convexidad derecha, más que determina deformidad de la caja torácica; fijación con barras lumbar.
Impresión diagnóstica: Examen sin evidencias de tromboembolismo pulmonar. Bronquiectasias en lóbulo inferior izquierdo y língula. Ateromatosis aortocoronaria.